INFORME DE TC DE TÓRAX

HALLAZGOS:
Árbol traqueo-bronquial principal permeable. Pulmones adecuadamente insuflados. Focos parcheados de opacidades en vidrio esmerilado, algunos condensantes, de distribución periférica y peribroncovascular, de predominio hacia segmentos posteriores y basales. Superficies pleurales y pericardio sin alteraciones. Corazón de tamaño normal. Grandes vasos mediastínicos de trayecto y calibre normales. No se observan linfonodos mediastínicos ni axilares aumentados de tamaño. Esqueleto torácico sin lesiones infiltrativas ni traumáticas. Disminución difusa de la densidad hepática, compatible con esteatosis.

IMPRESIÓN:
Hallazgos tomográficos altamente sugerentes de neumonía por COVID-19. Esteatosis hepática.